Informe de TC de tórax

Hallazgos:
Árbol traqueo-bronquial principal permeable. Bronquio traqueal para el lóbulo superior derecho. No se observa imágenes de condensación. Bandas parenquimatosas de aspecto cicatricial en el segmento basal posterior derecho y sutura metálica, donde en estudio previo se observaba una cavitación. No se observa nuevas cavitaciones. Algunos nódulos calcificados en el segmento apicoposterior de LSI, el mayor de 4 mm (imagen 56) discreta retracción pleural, de aspecto residual. Nódulos de 4 mm ubicados en el segmento superior del LID (Imagen 154) y en el segmento apical de LSD (Imagen 113). Han disminuido significativamente las opacidades en vidrio esmerilado perihiliares derechas. Superficies pleurales y pericardio sin alteraciones. Corazón de tamaño normal. Grandes vasos mediastínicos de trayecto y calibre normales. Ateromatosis cálcica aortica. Linfonodo paratraqueal inferior izquierdo mide 9 mm. No se observa otros linfonodos mediastínicos aumentados de tamaño. Algunos linfonodos hiliares derechos, también sin cambios. Esqueleto torácico sin lesiones traumáticas ni infiltrativas evidentes. Pequeña hernia hiatal por deslizamiento.

Impresión:
Pequeños nódulos pulmonares bilaterales, de naturaleza indeterminada. Ateromatosis cálcica aórtica. Hernia hiatal.